TC de tórax
Descripción de hallazgos: Árbol traqueo-bronquial principal permeable. No se observa imágenes de condensación ni nódulos sospechosos. Finas opacidades lineales en el aspecto posterior de ambos lóbulos inferiores, posiblemente por hipoinsuflación. Superficies pleurales y pericardio sin alteraciones. Corazón de tamaño normal. Grandes vasos mediastínicos de trayecto y calibre normales. No se observan linfonodos mediastínicos aumentados de tamaño. Esqueleto torácico sin lesiones óseas traumáticas agudas ni destructivas. Cambios degenerativos de la columna torácica con formación de puentes óseos en segmento dorsal bajo. Os acromial derecho como variante anatómica.
Impresión: Examen sin hallazgos patológicos significativos.